DESCRIPCIÓN DE HALLAZGOS: Examen técnicamente adecuado, con buena opacificación de la arteria pulmonar y sus ramas. No se observan defectos de llene endovasculares en el árbol arterial pulmonar compatibles con trombos. Tronco de la arteria pulmonar de 20 mm de diámetro. Relación VD/VI < 1. Grandes vasos mediastínicos sin alteraciones. Escasas placas ateromatosas calcificadas en el arco aortico. Linfonodos mediastínicos de tamaño normal. Corazón de tamaño normal. No se observa derrame pericárdico. Leve derrame pleural bilateral, mayor a derecha. Atelectasia basal derecha. Árbol traqueo-bronquial principal permeable. Pulmones adecuadamente insuflados. Múltiples nódulos sólidos pulmonares de hasta 13 mm, compatibles con implantes secundarios.
IMPRESIÓN DIAGNÓSTICA: Examen negativo para tromboembolismo pulmonar. Múltiples implantes secundarios pulmonares. Derrame pleural bilateral, mayor a derecha. Atelectasia basal derecha.